Tomografía computada de tórax

Descripción de hallazgos:
Árbol traqueo-bronquial principal permeable. Se ha resuelto nódulo en el segmento posterior del lóbulo superior derecho. Han aparecido algunas densidades nodulares centrolobulillares en el segmento basal posterior del lóbulo inferior izquierdo y han aumentado discretamente las del segmento lateral del lóbulo medio y del segmento apicoposterior del lóbulo superior izquierdo; las del lóbulo inferior derecho persisten sin variaciones significativas. Opacidad pulmonar focal alargada en el segmento superior del lóbulo inferior derecho y pequeño nódulo en vidrio esmerilado de 3 mm en el segmento basal lateral del lóbulo inferior izquierdo, sin cambios. Grandes vasos mediastínicos de trayecto y calibre conservados. Corazón de tamaño normal. No observo linfonodos mediastínicos aumentados de tamaño, algunos están calcificados. Líquido laminar residual pleural derecho. Persiste tenue lesión esclerótica del aspecto lateral del 7mo arco costal derecha sin cambios. No se observa lesiones óseas de aspecto agresivo. Pequeños nódulos hepáticos izquierdos de aspecto quístico.

Impresión:
Resolución del nódulo vidrio esmerilado del lóbulo superior derecho. Signos inflamatorios de la vía aérea pequeña bilaterales, de leve mayor cuantía. Resto sin cambios significativos.